TOMOGRAFÍA COMPUTADA DE TÓRAX
HALLAZGOS: Artefacto de movimiento que limita la interpretación de las imágenes. Examen con buena opacificación de la arteria pulmonar y sus ramas. No se observa defectos de llene en el árbol arterial pulmonar compatibles con trombos. Tronco de la arteria pulmonar de 26 mm de diámetro, de menor magnitud que estudio previo. Cámaras cardiacas de tamaño conservado, con relación VD/VI < 1. Cambios postquirúrgicos de pleuroneumonectomía izquierda, con cavidad hidroaérea del hemitórax ipsilateral, con mayor cantidad de líquido que estudio previo. Muñones del bronquio fuente izquierdo y arteria pulmonar izquierda sin dehiscencias. Clips quirúrgicos en mediastino. Se ha retirado tubo pleural izquierdo. No se observa neumotórax derecho. Resolución del neumomediastino y del enfisema de las partes blandas de la pared torácica. El segmento proximal remanente de la vena intercostal superior izquierda presenta un trombo central en el lumen. Árbol tráqueo-bronquial principal permeable. Bandas atelectásicas basales derechas. No se observa linfonodos mediastínicos aumentados de tamaño. Resección parcial de 6to y 7mo arcos costales laterales izquierdos y fractura de 5to arco costal lateral izquierdo.
IMPRESIÓN: Examen sin evidencias de tromboembolismo pulmonar. Cambios postquirúrgicos de pleuroneumonectomía izquierda. Trombosis de remanente de vena intercostal superior izquierda.